Tomografía computada de tórax

Descripción de hallazgos:
Árbol tráqueo-bronquial principal permeable. Atelectasia de segmento apicoposterior de LSI. Bronquiectasias centrales en el segmento apical del LSD, segmento superior del LID, segmento anterior y apicoposterior del LSI y segmento superior del LII. En relación a estas bronquiectasias se observa impactación mucosa de algunos bronquios subsegmentarios, densidades nodulares centrolobulillares con morfología en árbol en brote y algunos focos de condensación peribronquiales con imágenes nodulares no mayores de 3 a 4 mm. Ambos pulmones presentan áreas de atenuación en mosaico Grandes vasos mediastínicos de trayecto y calibre normal. No se observa derrame pleural. No se observa linfonodos mediastínicos aumentados de tamaño. Incidentalemente adenopatías axilares izquierdas de hasta 12 cm.

Impresión:
Bronquiectasias bilaterales mayor en el LSI. Los focos de condensación peribronquiales de aspecto nodular pueden corresponder a un compromiso infeccioso sobreagregado a su enfermedad de la vía aérea.